Tomografía computada de tórax

Descripción de hallazgos:
En el territorio vascular pulmonar no se observan defectos de llene que sugieran trombo embolismo. El tronco de la arteria pulmonar es de calibre normal. La relación ventrículo derecho - ventrículo izquierdo es menor de 1. Tráquea y bronquios permeables. No se observan focos de condensación. Superficies pleurales normales.

Impresión diagnóstica:
Examen negativo para tromboembolismo.